INFORME DE TC DE TÓRAX

HALLAZGOS:
Tráquea y bronquios principales permeables. Masa pulmonar hipovascular del LID, de aspecto neoplásico, mal delimitada, mide aproximadamente 83 x 80 x 63 mm, que amputa estructuras broncovasculares y se asocia a atelectasia total del LID. Se acompaña de derrame pleural masivo, con densidad de agua, con múltiples engrosamientos pleurales nodulares que realzan con el medio de contraste. Aquellos ubicados en el aspecto anterolateral del receso costodiafragmático derecho impresionan infiltrar la pared torácica y no se identifica tejido extrapleural derecho, el hemidiafragma derecho está evertido. El derrame determina atelectasias parciales del LSD y LM. Enfisema pulmonar centrolobulillar leve. No se observa derrame pleural izquierdo ni neumotórax. Corazón de tamaño normal. Ateromatosis coronaria. Pericardio sin alteraciones. Stent en arterias CD y circunfleja. Grandes vasos mediastínicos de calibre normal. Ateromatosis aórtica y supraaórtica. Linfonodos diafragmáticos anteriores y posteriores derechos de hasta 11 mm. Nódulo tiroideo derecho hipodenso de 9 mm. Esqueleto torácico sin lesiones de aspecto agresivo. Litiasis calcificada en la vesícula biliar.

IMPRESIÓN:
Masa del LID, asociada a derrame pleural extenso y engrosamiento pleural nodular ipsilateral, de aspecto neoplásico, con posible infiltración de la pared torácica. Adenopatías diafragmáticas derechas. Ateromatosis aortocoronaria y supraaaórtica. Colecistolitiasis.